Hallazgos:
Árbol traqueobronquial principal permeable. Menor extensión y densidad de los focos de condensación en el segmento apicoposterior del lóbulo superior izquierdo y en el segmento superior del lóbulo inferior izquierdo, con resolución de los focos en segmentos basales. En particular en el segmento apicoposterior del LSI se identifican imágenes hipodensas centrales en relación a focos condensantes que sugiere excavación. Tenues opacidades nodulares en vidrio esmerilado en el segmento posterior del LSD. Atelectasia del segmento superior y basal posterior del LII. Atelectasia subsegmentaria basal derecha. Enfisema paraseptal bilateral leve. Derrame pleural leve izquierdo y laminar a derecha. Grandes vasos mediastínicos de trayecto y calibre normal. Corazón de tamaño normal, sin derrame pericárdico. Linfonodo paratraqueal inferior izquierdo de 11 mm. Esqueleto óseo torácico sin lesiones de aspecto agresivo.

Impresión diagnóstica:
Menor extensión y densidad de los focos de neumonía multilobar, con dos focos sugerentes de cavitación. Leve derrame pleural izquierdo. Resto del estudio sin cambios significativos.